Hallazgos:
Árbol tráqueo-bronquial principal permeable. Grandes vasos mediastínicos de trayecto y calibre normal. Pulmones bien insuflados, sin imágenes de condensación. En segmento anteromedial del lóbulo inferior izquierdo se observa nódulo subpleural de 4 mm (imagen 224). No se observa derrame pleural. No se observa linfonodos mediastínicos aumentados de tamaño. Corazón de tamaño normal. Cambios degenerativos de columna vertebral. Resto de esqueleto torácico sin alteraciones. Hígado de tamaño y forma normal, presenta lesiones hipodensas, mal definidas, en segmento V-VIII. Vesícula biliar de pared engrosada y vía biliar dilatada. Hallazgos compatibles con primario ya conocido.

Impresión diagnóstica:
Sin evidencia de diseminación torácica.